HALLAZGOS: Tubo traqueal con extremo distal en bronquio fuente derecho. Ocupación parcial por contenido mucoso del bronquio izquierdo. Examen limitado por artefacto de movimiento. Bronquios principales y tráquea permeables, con algunas secreciones luminales. Pulmones disminuidos de volumen, con importante atelectasia a ambos lóbulos inferiores y elementos de fibrosis intra e inter lobulillares de predominio basal periférico, asociadas a bronquiectasias por tracción. Sin derrame pleural. Pericardio sin alteraciones. Corazón aumentado de tamaño. Aumento de calibre de la arteria pulmonar y sus ramas, el tronco de la arteria pulmonar mide 33 mm. Aorta de calibre normal, con placas de ateromas parcialmente calcificadas en aorta y ramas supra aórticas. No se observa linfonodos mediastínicos mayores a 10 mm. Linfonodos hiliares derechos, de hasta 12 mm. No se observan lesiones óseas destructivas. Nódulo tiroideo izquierdo de 9 mm. Sonda enteral con extremo distal en cuerpo gástrico. Las imágenes disponible del abdomen superior se observa imágenes hipodensas en el espesor del bazo, de menos de 10 mm.
IMPRESIÓN: Intubación monobronquial derecha. Atelectasia de ambos lóbulos inferiores, con condensación atelectásica en lóbulo inferior izquierdo. Enfermedad pulmonar intersticial, con elementos de fibrosis. Cardiomegalia. Adenopatías hiliares derechas, inespecíficas. Nódulo tiroideo izquierdo. Lesiones hipodensas esplénicas, de pequeño tamaño, se sugiere valoración dirigida.